Descripción de hallazgos:
Árbol traqueo bronquial principal permeable. Bronquiectasias cilíndricas en base pulmonar izquierda. Persisten los focos de condensación en los lóbulos superiores, que si bien han disminuido de densidad, se ha agregado un nuevo foco de condensación marginado por vidrio esmerilado en la región apical izquierda. También ha progresado el foco de condensación lobar inferior izquierdo, que actualmente compromete los segmentos basales posterior, lateral y anteromedial. Persisten las opacidades en vidrio esmerilado bilateral. Leve derrame pleural izquierdo, no presente en estudio previo. Grandes vasos mediastínicos de calibre normal. Placas calcificadas en arco aórtico, vasos supraorticos y arterias coronarias. Corazón de tamaño normal. Adenopatías paratraqueales inferiores bilaterales, de hasta 11 mm. Estructura ósea torácica sin lesiones destructivas o infiltrativas. Resto del estudio sin cambios significativos.

Impresión diagnóstica:
Focos de condensación pulmonar bilaterales, que han aumentado en base izquierda y se ha agregado un nuevo foco apical izquierdo. Dado su evolución pueden corresponder a focos de neumonía organizada y/o extensión de un proceso infeccioso inflamatorio. Derrame pleural izquierdo, leve. Discreto aumento de tamaño de las adenopatías mediastínicas, posiblemente reactivas.